TC de tórax

Hallazgos:
Tráquea y bronquios principales permeables. En el parénquima pulmonar se observa un compromiso difuso en vidrio esmerilado que compromete ambos pulmones, mayor en las bases, con aspecto de una neumonía por germen oportunista (Pneumocystis Jirovecii). No se observan nódulos ni quistes pulmonares. Bandas atelectásicas basales. Superficies pleurales normales. En el mediastino los grandes vasos presentan configuración y calibre normal. Corazón de tamaño conservado. No se observa aumento de tamaño de linfonodos mediastínicos, sin embargo los linfonodos hiliares bilateralmente son prominentes. Incidentalmente se observan adenopatías retroperitoneales. Quiste renal izquierdo.

Impresión diagnóstica:
Hallazgos tomográficos compatibles con neumonía por Pneumocystis Jirovecii. Adenopatías retroperitoneales.